Informe de TC de tórax

Antecedentes:
Accidente de tránsito. Politraumatizado. Contusión pulmonar. Hematoma retroperitoneal.

Hallazgos:
Vía aérea permeable. Engrosamiento de paredes bronquiales. Pequeño foco de relleno alveolar en el segmento basal medial derecho y algunas opacidades en vidrio esmerilado y de relleno alveolar posterior en ambos lóbulos inferiores. Leve aumento atenuación en vidrio esmerilado en el segmento superior del lóbulo inferior izquierdo. No se observa derrame pleural. Mínimo neumotórax bilateral. Aorta de trayecto y calibre conservado. Arteria pulmonar de calibre normal. Corazón normal. No se observan hallazgos sugerentes de hematoma mediastínico. Leve cantidad de aire en el mediastino y la región hiliar izquierda. Estructura ósea sin lesiones.

Impresión diagnóstica:
Signos de contusión pulmonar en los lóbulos inferiores. Mínimo neumotórax bilateral y neumomediastino. Se sugiere controlar.